INFORME DE TC DE TÓRAX
DESCRIPCIÓN DE HALLAZGOS: Vía aérea principal permeable. Secreciones espumosas en el lumen traqueal. Opacidad en vidrio esmerilado en el LII, con áreas con patrón en árbol en brote. Persisten las opacidades lineales de aspecto cicatricial asociadas a bronquiolectasias por tracción apicales y basal derecha, sin cambios. El nódulo pulmonar en el segmento basal posterior del lóbulo inferior izquierdo en el presente control ya no se observa. Cambios postquirúrgicos con material de sutura en la periferia del lóbulo superior derecho, el que se encuentra disminuido de volumen. No se observa derrame pleural. Grandes vasos mediastínicos de trayecto y calibre conservados. Corazón de tamaño normal. Linfonodos mediastínicos de tamaño normal.
IMPRESIÓN: Opacidad del lóbulo inferior izquierdo de probable etiología inflamatoria-infecciosa. Cambios de aspecto post actínico apicales bilaterales, sin cambios.